Informe de TC de tórax

Hallazgos:
Árbol traqueobronquial permeable, con múltiples bronquiectasias cilíndricas y quísticas de predominio en lóbulos inferiores, sin cambios significativos respecto a estudio previo, presentan tapones mucosos, algunos de ellos calcificados. Engrosamiento bronquial difuso. Atelectasia cicatricial del lóbulo superior izquierdo, con múltiples bronquiectasias quísticas y varicosas. Engrosamiento pleuropulmonar apical anterior cicatricial de pulmón izquierdo sin cambios. Patrón de atenuación en mosaico de perfusión bilateral y nódulos centrolobulillares bibasales, de similar extensión que en estudio previo. No se observa focos de condensación ni nódulos de carácter sospechoso. Tronco de arteria pulmonar de 33 mm. Aorta ascendente de 28 mm de diámetro. Aorta descendente de calibre conservado. Corazón de tamaño conservado. No se observa derrame pericárdico, tampoco derrame pleural. Adenopatías paratraqueales de 11 mm de similar tamaño que en estudio previo. No se observan lesiones óseas destructivas en el esqueleto torácico.

Impresión:
Bronquiectasias bilaterales y signos de bronquiolitis constrictiva sin cambios. Dilatación de la arteria pulmonar. Atelectasia cicatricial del lóbulo superior derecho.